Antecedentes: Tumor testicular, seguimiento. Se compara con scanner de junio de 2018.
Descripción de hallazgos: Vía aérea principal permeable. No se observa focos de condensación. Leve enfisema pulmonar paraseptal. Dos pequeños nódulos sólidos de 3 mm en el segmento basal anteromedial del lóbulo inferior izquierdo, que no han variado. No han aparecido otros nódulos. Grandes vasos mediastínicos permeables y de calibre normal. Corazón de tamaño normal. No se observa derrame pleural ni pericárdico. Linfonodos mediastínicos normales. Sin lesiones óseas de carácter agresivo.
Impresión diagnóstica: Pequeños nódulos pulmonares izquierdos sin cambios. Enfisema pulmonar.